INFORME DE TC DE TÓRAX

DESCRIPCIÓN DE HALLAZGOS:
Enfisema centro-lobulillar, comprometiendo ambos pulmones con mayor compromiso de los lóbulos superiores y segmentos superiores de los lóbulos inferiores. Pequeño nódulo de 2 mm. de diámetro en el segmento ápico posterior del lóbulo superior izquierdo. Las estructuras vasculares mediastínicas no presentan alteraciones. No se observa linfonodos mediastínicos aumentados de tamaño. Cámaras cardiacas de tamaño normal.

IMPRESIÓN:
Pequeño nódulo pulmonar de naturaleza indeterminada en el lóbulo superior izquierdo.